Tomografía computada de tórax
Hallazgos: Árbol traqueobronquial principal de calibre normal y permeable. Respecto a examen previo han aparecido extensas opacidades en vidrio esmerilado preferentemente en lóbulos inferiores. Persisten los focos de condensación bilaterales de distribución periférica y peribroncovascular, que actualmente presentan compromiso central predominantemente basal, asociadas a opacidades perilobulillares y algunas opacidades en banda que se extienden hacia la pleura. Bronquiolectasias por tracción en relación a algunos focos de condensación, sin cambios. No se observa panalización. No hay derrame pleural ni neumotórax. Corazón de tamaño normal, con calcificaciones valvulares y en arterias coronarias, sin derrame pericárdico. Grandes vasos del mediastino de calibre normal. Aorta elongada, con calcificaciones parietales a nivel del arco y su porción descendente. Adenopatias mediastínicas.
Impresión diagnóstica: La aparicion de vidrio esmerilado sugiere infeccion por germen oportunista o exacerbacion de enfermedad pulmonar difusa de base. Persiste patrón de neumonía organizada. Ateromatosis aórtica y de las arterias coronarias. Calcificaciones valvulares aórticas, mitrales y tricúspidea. Adenopatìas mediastinicas.